Tomografía computada de tórax
Hallazgos: Árbol tráqueo-bronquial principal permeable. Grandes vasos mediastínicos de trayecto y calibre normal. Pulmones adecuadamente insuflados, con enfisema paraseptal y centrolobulillar de predominio en ambos lóbulos superiores, sin cambios respecto a examen previo. Nódulos descritos en examan anterior se mantienen estables. No se observa derrame pleural. Linfonodos mediastínicos, el mayor de 10 mm y algunos calcificados. Corazón de tamaño normal.
Impresión diagnóstica: Enfisema pulmonar y nódulos pulmonares sin cambios significativos respecto a examen previo.